TC de tórax
Descripción de hallazgos: Árbol tráqueo-bronquial principal permeable. No se observa imágenes de condensación. Moderado enfisema centroacinar y paraseptal en los lóbulos superiores. Persisten finas opacidades reticulares y en vidrio esmerilado subpleurales anteriores y posteriores en ambos pulmones, mayor a derecha, sin imágenes de panalización, que no han variado significativamente. Nódulos pulmonares sólidos de 5 mm (imagen 91) en el segmento anterior del LSD, de 4 mm (imagen 173) en segmento basal posterior del LID y de 4 mm (imagen 114) en segmento superior del LII. Persisten nódulos base pleural de 5 y 4 mm a derecha (imagen 213 y 134) y de 3 mm a izquierda (imagen 161), sin cambios. No se identifica derrame pleural. Corazón de tamaño normal. Pericardio sin alteraciones. Ateromatosis cálcica aorto-coronaria y en troncos supraaórticos. Lesión esclerótica en el cuerpo vertebral de T1, sugerente de foco de enostosis. Cambios degenerativos de la columna dorsal. Leve aumento de tamaño de la glándula tiroides. Pequeña hernia hiatal por deslizamiento. Nódulo suprarrenal derecho de 15 mm, sugerente de adenoma, sin cambios. Imágenes de aspecto quístico en el riñón izquierdo.
Impresión: Moderado enfisema pulmonar asociado a enfermedad pulmonar intersticial difusa, inconsistente con UIP, con mayor probabilidad relacionada al tabaco (DIP), estable. Pequeños nódulos pulmonares de naturaleza indeterminada, sin cambios. Ateromatosis cálcica aorto-coronaria y de troncos supraaórticos. Adenoma suprarrenal derecho, sin cambios. Pequeña hernia hiatal.